Descripción de hallazgos:
Tráquea y bronquios principales permeables. En parénquima pulmonar compromiso difuso caracterizado por pequeños nódulos, algunos bien delimitados y otros en “vidrio esmerilado”, de patrón perilinfático, distribuidos preferentemente en ambos lóbulos superiores, lóbulo medio y língula, bilaterales. Se asocia a algunos septos engrosados y a dos pequeños quistes en segmento anterior del LSD. No se observa compromiso peribroncovascular. Neumotórax izquierdo laminar. Leve derrame pleural izquierdo. Atelectasia pasiva a nivel del seno costofrénico izquierdo. En el mediastino no se observa adenopatías. Aorta y arteria pulmonar de calibre normal. Las arterias bronquiales se observan prominentes. Esófago torácico de características normales. Tubo pleural ingresando por la pared torácica inferior izquierda con su extremo distal a nivel del vértice pulmonar izquierdo. En forma incidental las imágenes incluyen al abdomen superior. Se observa un pequeño cálculo calcificado a nivel del bacinete vesicular.

Impresión diagnóstica:
Neumotórax izquierdo drenado, actualmente laminar. Compromiso pulmonar de distribución perilinfática, se sugiere estudio histológico. Colelitiasis.